Tomografía computada de tórax
Hallazgos: Examen técnicamente adecuado, con buena opacificación de la aorta, arteria pulmonar y sus ramas. Aorta torácica y vasos supraaorticos de calibre y trayecto conservados en todos sus segmentos evaluables. Tronco de la arteria pulmonar de 23 mm de diámetro. Cámaras cardiacas de tamaño conservado, con relación VD/VI < 1. No se observan linfonodos mediastínicos aumentados de tamaño. Superficies pleurales y pericardio sin alteraciones. Árbol traqueo-bronquial principal permeable. Pulmones adecuadamente insuflados, sin imágenes de condensación ni nódulos. Esqueleto torácico sin lesiones traumáticas ni infiltrativas evidentes.
Impresión: Examen sin hallazgos de significado patologico.